Informe de TC de tórax

Descripción de hallazgos:
Prótesis biológica de la válvula aórtica, bien posicionada, de 23 mm de diámetro externo, los elementos valvulares se presentan engrosados y severamente calcificados, de movilidad limitada. No se identifica evidencia de pannus ni trombosis a este método. No se observa fístulas, ni seudo aneurismas para valvulares. La evaluación de arterias coronarias limitada por alta frecuencia cardíaca durante estudio, en esta condiciones se observa orígenes coronarios permeables, enfermedad ateromatosa calcificada de arterias coronarias nativas, lesiones de aspecto significativas en el tercio medio de arteria DA, y el tercio medio de arteria circunfleja, esta última corresponde al vaso dominante. puente permeable de mamaria interna arteria DA. La raíz aórtica mide : 24 mm a nivel del anillo. 31 mm en los senos. 24 mm en la unión seno tubular. Se observa elemento periaórtico denso probablemente anillo de refuerzo en la aorta ascendente tubular proximal, a este nivel el calibre es de 22 mm, inmediatamente distal alcanza diámetro de 29 mm. No hay calcificación significativa de la aorta ascendente, el arco es de calibre normal, presentando origen conjunto de arteria innominada y carótida común izquierda, hay calcificación moderada a severa y placas no calcificadas de superficie irregular en el arco y aorta torácica descendente. Los troncos supraaórticos son permeables. El VI tiene un diámetro diastólico de 40 mm, diámetro sistólico de 32 mm, espesor de la pared septal 13 mm, pared lateral 12 mm. Fracción de eyección es de 62%, sin alteración regional de la motilidad. Sutura de alambre con consolidación del esternón, se observa contacto directo de la pared libre del VD con la segunda asa, y movilidad limitada en la reconstrucción dinámica lo que sugiere presencia de adherencias a este nivel. Árbol traqueo-bronquial principal permeable. No se identifican imágenes de condensación ni nódulos sospechosos. Superficie pleural y pericárdica sin alteraciones No se observan linfonodos mediastínicos aumentados de tamaño. Esqueleto torácico visible sin lesiones traumáticas ni infiltrativas evidentes. Electrodos epipericárdicos en posición paracardiaca derecha.

Impresión:
Prótesis biológica de la válvula aórtica con degeneración cálcica avanzada de los velos. No hay dilatación significativa de la aorta ascendente. Enfermedad ateromatosa coronaria, puente permeable mamaria interno izquierdo a DA. Lesión de aspecto significativa en la rama circunfleja dominante. Hipertrofia concéntrica del VI con función sistólica conservada. Ateromatosis aórtica, calcificación moderada a severa del arco.